Descripción de hallazgos: Vía aérea principal permeable. No se observa focos de condensación. Compromiso pulmonar difuso bilateral, caracterizado por bronquiectasias y bronquioloectasias por tracción y escasas opacidades reticulares, de distribución periférica y predominio basal. No se observa panalización. No se observa derrame pleural. Vena cava superior izquierda persistente que recibe a la vena hemiácigos imprsesiona drenar en el seno coronario. No se identifica la vena cava superior y las venas del cuello llegan a través de la vena innominada a la vena cava izquierda persistente. Corazón de tamaño conservado. El tronco de la pulmonar es de mayor diámetro que la aorta ascendente. Leve cantidad de líquido pericárdico. Linfonodos mediastínicos de tamaño conservado. Linfonodos supraclaviculares izquierdos, levemente aumentados de tamaño.
Impresión: Enfermedad pulmonar intersticial fibrosa, secundaria a colagenopatía. Hallazgos sugerentes de hipertensión pulmonar. Leve derrame pericárdico. Vena cava superior izquierda persistente con ausencia de vena cava superior.